Tomografía computada de tórax

Descripción de hallazgos:
Tráquea y bronquios principales permeables. Nódulo de 20 mm en LSD (imagen 27), nódulo satélite de 7 mm. Pequeñas opacidades lineales y ovaladas para cisurales compatible con linfonodos intrapulmonares. Tiroides aumentada de tamaño, con nódulo en el LD de 40 mm. No hay adenopatías mediastínicas. Pericardio y superficie pleural de características normales.

Impresión:
Nódulo pulmonar del LSD, por su tamaño es sospechoso de una lesión neoplásica, en el contexto clínico probablemente corresponde a implante. Bocio nodular.